TC DE TÓRAX
HALLAZGOS: Arbol tráqueo bronquial principal permeable. Se obtuvo adecuada representación del territorio de arteria pulmonar con inyección de contraste endovenoso, no encontrando defectos de llene que requieren la presencia de trombos. El tronco de la arteria pulmonar de calibre normal. Corazón de tamaño normal. No hay alteraciones del pericardio. Gruesas bandas parenquimatosas pulmonares en ambos lóbulos inferiores compatibles con atelectasias. Pequeño foco de condensación del segmento lingular inferior, periférico. No observo derrame pleural. Leve neumoperitoneo visible en los cortes abdominal.
IMPRESIÓN: Examen sin evidencias de trombo embolismo pulmonar.